Hallazgos: Árbol traqueo-bronquial principal permeable. En el segmento basal posterior del lóbulo inferior izquierdo se observan algunas bronquiectasias periféricas cilíndricas e imágenes quísticas, que hacia su aspecto más basal se observan agrupadas y se asocian a una opacidad nodular de 16 x 11 mm. Algunas de estas dilataciones bronquiales muestran focos de relleno peribronquiales y una calcificación gruesa, posiblemente endobronquial. Pequeños focos de relleno alveolar y opacidades nodulares peribronquiales en la língula. Nódulo pulmonar sólido de 9 mm la perfieria del lóbulo medio de contornos lobulados y con broncograma aéreo (Imagen 173). Nódulo de 4 mm con patrón de calcificación benigno en el segmento apical del lóbulo superior derecho (imagen 59). Leve enfisema pulmonar paraseptal y trazas de enfisema pulmonar centrolobulillar. No se observa derrame pleural. Corazón de tamaño normal. Calcificaciones coronarias y del plano sinusal aórtico. Grandes vasos mediastínicos de trayecto y calibre normales. Calcificaciones aórticas y de vasos supraaórticos. Adenopatías mediastínicas paratraqueales superiores derechas, prevasculares y paratraqueales inferiores bilaterales de hasta 13 mm en su eje menor. Esqueleto torácico sin lesiones traumáticas ni destructivas.
Impresión diagnóstica: Bronquiectasias en el lóbulo inferior izquierdo e imágenes de ocupación bronquial. Imagen nodular asociado a las bronquiectasias del LID, que si bien pudiera ser de origen inflamatorio infeccioso, dado sus características se sugiere controlar ( 6 a 8 semanas) para descartar etiología neoplásica subyacente. Nódulo pulmonar en lóbulo medio, con algunos elementos de carácter sospechoso. Pequeño foco de bronquiolitis infecciosa en la língula. Leve enfisema pulmonar. Adenopatías mediastínicas. Ateromatosis aortocoronaria y de vasos supraaórticos.